Hallazgos:
Árbol traqueo-bronquial principal permeable. Pulmones adecuadamente insuflados, sin imágenes de condensación ni nódulos. Bulas subpleurales apicales bilaterales y líneas cicatriciales en ambos lóbulos superiores y sutura metálica en LSI. Placas pleurales izquierdas parcialmente calcificadas. Corazón de tamaño normal. Pericardio sin alteraciones. Grandes vasos mediastínicos de trayecto y calibre normales. No se observan linfonodos mediastínicos aumentados de tamaño. Esqueleto torácico sin lesiones.

Impresión:
Bulas apicales subpleurales bilaterales. Líneas cicatriciales en ambos lóbulos superiores.